Tomografía computada de tórax

Hallazgos:
Vía aérea principal permeable. Atelectasia parcial de todos los lóbulos, predominantemente del medio e inferior derecho. No se identifican nódulos sospechosos. Leve derrame pleural derecho, sin signos de loculación. Corazón de tamaño normal. No se observa derrame pericárdico. Grandes vasos mediastínicos permeables, de calibre normal. No se observan adenopatías. No se identifican lesiones óseas de aspecto agresivo. Clips quirúrgicos en el lecho vesicular.

Impresión diagnóstica:
Leve derrame pleural derecho no loculado. Atelectasias bilaterales.